TC de tórax
Antecedentes clínicos de tu de lengua en control. Hallazgos. Tráquea y bronquios de calibre normal, permeables. No se identifican lesiones nodulares pulmonares ni áreas de condensación. Bandas atelectásicas subsegmentaria bibasales mayor a izquierda. No hay evidencias de derrame pleural. Corazón de tamaño normal. Calcificaciones en arterias coronarias. Arteria pulmonar de calibre conservado. Aorta de calibre y trayecto normales, con placas de ateroma calcificada las áreas igual que en tronco vasculares supraaórticos, que no determinan lesiones obstructivas. No se identifican adenopatías en el mediastino. Esófago sin lesiones. Glándula tiroides con lesión nodular sólida quística izquierda ya descrita en tomografía de cuello. Cambios degenerativos de la columna dorsal. Hemangioma en cuerpo vertebral de T8. No se identifican lesiones óseas destructivas. Quistes simples hepáticos. Asimetría renal, con menor tamaño izquierdo.
Impresión: Examen sin evidencias de diseminación al tórax por su enfermedad de base. Ateromatosis aortocoronaria y de troncos vasculares supraaórticos.